Informe de TC de tórax
Descripción de hallazgos: Vía aérea principal permeable. No se observa focos de condensación ni nódulos pulmonares mayores de 3 mm. Áreas de enfisema centrolobulillar bilaterales. No se observa derrame pleural. Grandes vasos mediastínicos de trayecto y calibre conservados. Corazón de tamaño normal. Linfonodos mediastínicos de tamaño normal. Esqueleto óseo sin evidencias de lesiones destructivas.
Impresión diagnóstica: Examen sin evidencias de diseminación secundaria. Enfisema pulmonar.